TC de tórax
Antecedentes clínicos: CA de colon metastásico.
Descripción de hallazgos: Vía venosa en vena cava superior. En el territorio vascular pulmonar no se observan defectos de llene que sugieran trombos. El tronco de la arteria pulmonar de calibre en el límite de la normalidad mide 30 mm. Corazón de tamaño normal. La relación VD - VI es menor de 1. Aorta torácica trayecto y calibre conservado. No se observan adenopatías hiliares o mediastínicas. Tráquea y bronquios permeables. Derrame pleural derecho moderado, sin signos de tabicación. Atelectasia del lóbulo inferior derecho en relación al derrame. Derrame pleural marginal izquierdo y escasa atelectasia basal. Focos de aumento atenuación en vidrio esmerilado en el lóbulo superior izquierdo de predominio periférico. No se identifican focos de condensación. No hay nódulos sospechosos. Pared torácica sin lesiones.
Impresión: Examen sin hallazgos sugerentes de tromboembolismo pulmonar. Moderado derrame pleural derecho y marginal izquierdo. Atelectasia pasiva pulmonar secundaria. Focos de vidrio esmerilado en el lóbulo superior izquierdo que pueden ser de origen inflamatorio.